TC de tórax

Descripción de hallazgos:
Se logra adecuado contraste a nivel de arteria pulmonar y ramas segmentarias. No se observan defectos de llene sugerentes de trombos. No se observa dilatación de las arterias bronquiales. Aumento de calibre del tronco de la arteria pulmonar (32 mm) Aumento de tamaño del VD y la aurícula derecha. Relación VD/VI mayor a 1. Defecto de Árbol tráqueo-bronquial principal permeable. Grandes vasos mediastínicos de trayecto y calibre normal. Pulmones bien insuflados, sin imágenes de condensación. No se observa patrón de atenuación en mosaico. Tenues densidades centrolobulillares bilaterales. No se observa derrame pleural. No se observa linfonodos mediastínicos aumentados de tamaño.

Impresión:
Examen negativo para tromboembolismo pulmonar. Signos de comunicación interauricular. Dilatación del tronco de la arteria pulmonar y dilatación de cavidades derechas compatible con hipertensión pulmonar. Los nodulos centrolobulillares con atenuación en vidrio esmerilado también pueden constituir un signo de hipertensión pulmonar.